TC de tórax

Descripción de hallazgos:
Examen técnicamente adecuado, con buena opacificación de la artería pulmonar y sus ramas. No se observan defectos de llene endovasculares en el árbol arterial pulmonar compatibles con trombos. Tronco de la arteria pulmonar de 28 mm de diámetro. Valor en rango normal. Aorta ascendente de 33 mm de diámetro, aorta descendente de 25 mm de diámetro. Valores en rango normal. Relación VD/VI menor a 1. Árbol tráqueo-bronquial principal permeable. Como variante anatómica se observa segmento apicoposterior del LSI localizado posteriormente a la cisura mayor, formando parte del LII. El bronquio de este segmento emerge del bronquio fuente izquierdo. Pulmones bien insuflados, sin sombras de condensación ni nódulos. Superficies pleurales normales. Pericardio sin alteraciones. Linfonodos mediastínicos de tamaño normal. Corazón de tamaño normal. No se observan lesiones del esqueleto torácico.

Impresión:
Examen negativo para TEP.